INFORME DE TC DE TÓRAX

DESCRIPCIÓN DE HALLAZGOS:
Tubo traqueal bien posicionado. Tráquea y bronquios principales permeables. Leve cantidad de secreciones adosadas a la pared de la tráquea y bronquio derecho. Patrón de relleno alveolar multifocal de distribución difusa en ambos campos pulmonares, con respecto estudio previo los focos de consolidación han disminuido de densidad, manteniendo similar extensión. No observo lesiones pulmonares nuevas. No hay evidencia de neumotórax. Derrame pleural de leve cuantía bilateral sin cambios significativos. Corazón levemente aumentado de tamaño, calcificación muy severa del anillo valvular mitral. Calcificación severa de la aorta torácica y arterias coronarias. Múltiples adenopatías mediastínicas paratraqueales, subcarinales y en ambos hilios, que no presentan cambios significativos. Pericardio fino, sin derrame. Vía venosa yugular derecha con extremo distal en cava superior. Sonda enteral por esófago torácico con extremo distal a nivel gástrico.

IMPRESIÓN:
Extenso patrón de relleno alveolar multifocal, los focos han disminuido levemente de densidad con respecto a estudio previo, manteniendo similar extensión. Derrame pleural de leve cuantía bilateral. Adenopatías mediastínicas multicompartimentales. Calcificación severa del anillo de la válvula mitral. Ateromatosis aortocoronaria.